TC de tórax

Hallazgos:
Traquea y bronquios principales permeables. No se observa focos de consolidación. Nódulos pulmonares bilaterales sin variaciones significativas. No se observa derrame pleural. Grandes vasos mediastínicos de trayecto y calibre normales. Corazón de tamaño conservado. Linfonodos mediastínicos de hasta 12 mm en cadena mamaria derecha, prevasculares y paratraqueales, ya presentes en examen previo, sin variaciones. Reservorio de quimioterapia con catéter subclavio derecho con extremo distal en vena cava superior.

Impresión diagnóstica:
Control de Ca de vesícula. Nódulos pulmonares bilaterales, sin cambios significativos. Adenopatías mediastínicas sin variaciones.